HALLAZGOS:
Árbol tráqueo-bronquial principal de calibre normal y permeable. Opacidades en vidrio esmerilado bibasales asociadas a finas bandas atelectásicas basales izquierdas, y áreas de fibrosis. No hay derrame pleural ni neumotórax. Troncos arteriales supra aorticos y arteria pulmonar de calibre normales y permeables. Dilatación de aorta descendente parcialmente trombosada, asociada a divertículo aortico en el istmo. Corazón de tamaño normal, sin derrame pericardico. Linfonodos mediastínicos de hasta 13 mm.

IMPRESIÓN:
Opacidades en vidrio esmerilado bibasales asociadas a finas bandas atelectásicas basales izquierdas, y áreas de fibrosis. Dilatación aneurismática de aorta descendente, parcialmente trombosada. Adenopatias mediastínicas.